Tomografía computada de tórax
Hallazgos: Árbol traqueo-bronqueal principal permeable. Pulmones adecuadamente insuflados. No se observa focos de condensación, no han aparecido nódulo mayores a 6 mm. Superficies pleurales sin alteraciones. No se observa derrame pleural. Pericardio fino. Corazón de tamaño normal. Grandes vasos mediastínicos de trayecto y calibre conservados. Ateromatosis cálcica aortica y de los vasos supra-aorticos. Linfonodos mediastinicos de tamaño normal. No se observa lesiones óseas traumáticas ni infiltrativas. Reservorio de quimioterapia sobre el músculo pectoral mayor izquierdo con extremo distal de catéter en vena cava superior. Imagen nodular hipodensa en el lóbulo tiroideo derecho, mide 10 mm.
Impresión: Examen sin evidencia de diseminación torácica secundaria. Ateromatosis aórtica. Nódulo tiroideo derecho.